Tomografía computada de tórax
Hallazgos: Vía aérea principal permeable. No se observan imágenes de condensación. Atelectasias subsegmentarias en los lóbulos inferiores. Dos nódulos pulmonares de 2 mm en segmento posterior del lóbulo superior y segmento medial del lóbulo inferior a derecha. Nódulo calcificado en segmento superior del lóbulo inferior derecho, benigno. No se observa derrame pleural ni neumotórax. Grandes vasos mediastínicos de trayecto y calibre normales. Corazón de tamaño normal. No se observan linfonodos mediastínicos mayores de 10 mm.
Impresión diagnóstica: Diminutos nódulos pulmonares derechos de naturaleza indeterminada. Atelectasias subsegmentarias de lóbulos inferiores.